Hallazgos:
Examen técnicamente adecuado, con buena opacificación de la arteria pulmonar y sus ramas. No se observan defectos de llene en el árbol arterial pulmonar compatibles con trombos. Tronco de la arteria pulmonar de 25 mm de diámetro. Cámaras cardiacas de tamaño conservado, con relación VD/VI < 1. Pericardio sin alteraciones. Grandes vasos mediastínicos sin alteraciones. No se observan linfonodos mediastínicos aumentados de tamaño. Hematoma mediastinico de 7 cm. Opacidades en vidrio esmerilado mal delimitadas de predominio en lobulo superior derecho asociado a imágenes quísticas en el segmento apical del LSD. Derrame pleural bilateral leve y atelectasias basales pasivas secundarias. Secreciones traqueales. Resto del árbol traqueo-bronquial principal permeable. Fracturas de arcos anteriores de las costillas tercera a sexta izquierdas y primera a sexta derechas.

Impresión diagnóstica:
Examen sin evidencias de tromboembolismo pulmonar. Fracturas costales bilaterales. Hematoma mediastinico. Opacidades en vidrio esmerilado y quísticas pulmonares derechas que pueden estar en contexto de contusión pulmonar y focos de laceración pulmonar. Derrame pleural bilateral leve y atelectasias pasivas.